Hallazgos:
Dos drenajes pleurales izquierdos, el más caudal en estrecha relación con la cúpula frénica. El derrame pleural izquierdo loculado ha sido drenado prácticamente en su totalidad, persistiendo solo un pequeño lóculo periaórtico y basal posterior. Ha aparecido abundante líquido periesplénico y perihepático, con zonas de mayor densidad periesplénicas y perigástricas que posiblemente corresponden a coágulos. En el polo superior del bazo se aprecia una zona hipodensa periférica y adyacente a ella una colección sacular de medio de contraste de aproximadamente 2 cm de diámetro, aparentemente comunicada con una rama arterial. Condensación del lóbulo inferior izquierdo, con algunas imagenes redondeadas hipodensas en su espesor sugerentes de pequeños abscesos. Neumotórax izquierdo laminar anteroinferior. Pequeña condensacion en el segmento lingular inferior, también con centro hipodenso, sugerente de abscedación. Derrame pleural derecho de moderada cuantía, con fenómenos de atelectasia pasiva en el parénquima adyacente. Cámaras cardiacas de tamaño normal. Se observa menor realce subendocárdico en la pared lateral del VI, lo que puede corresponder a secuelas de infarto. Tubo endotraqueal en posicion adecuada. Acumulo de secreciones en el bronquio fuente izquierdo. Linea venosa con su extremo distal en vena cava superior. Sonda transesofágica con extremo distal en estómago.

Impresión:
Imagen compatible con pseudoaneurisma esplénico. La imagen hipodensa del bazo puede corresponder a infarto o laceración. Líquido perihepático y périesplénico con zonas de mayor densidad que pueden corresponder a coágulos. Focos de condensación pulmonares izquierdos con imagenes sugerentes de abscedación. Vaciamiento del empiema izquierdo, con pequeño loculo periaórtico residual. Derrame pleural derecho de moderada cuantía.